Informe de TC de tórax
Descripción de hallazgos: Examen técnicamente adecuado, con buena opacificación de la arteria pulmonar y sus ramas. No se observan defectos de llene en el árbol arterial pulmonar compatibles con trombos. Tronco de la arteria pulmonar de 29 mm de diámetro. Regurgitación del medio de contraste hacia las venas hepáticas. Cámaras cardiacas de tamaño conservado, con relación VD/VI < 1. Discreto derrame pericardico. Calcificaciones de la válvula mitral. Calcificaciones coronarias. Grandes vasos mediastínicos de calibre normal. Extensa ateromatosis mixta aórtico y vasos supraórticos. Placas predominanatemente blandas y de márgenes irregulares, de aspecto vulnerable, en el arco aórtico y aorta descendente, que no determinan estenosis significativa. Catéter venoso central derecho con extremo distal en vena cava superior. Adenopatías paratraqueal inferior derecha y subaortica de hasta 11 mm. Bocio tiroideo. Árbol traqueo-bronquial principal permeable. Engrosamiento de las paredes bronquiales, mayor en lóbulos inferiores. Leve enfisema paraseptal y trazas centroacinares. Nódulos pulmonares con atenuación en vidrio esmerilado centrolobulillares bilaterales difusos, de mayor cuantía en LM y língula, algunos de ellos con morfología en árbol en brote. Algunas opacidades parcheadas en vidrio esmerilado en segmentos medio-inferiores. Retículo subpleural asociada a bronquiectasias y bronquielectasias cilíndricas, quistes subpleurales, sin áreas claras de panalización, con gradiente céfalo-caudal. Secuelas de fracturas antiguas costales derechas sin cambios. Estómago parcialmente distendido, con aparente engrosamiento parietal del fondo. Cálculos en vesícula biliar de hasta 29 mm. Signos de nefropatía crónica.
Impresión: Sin evidencia de tromboembolismo pulmonar. Leve progresión de la enfermedad pulmonar interticial difusa fibrosante, con patrón de posible UIP. Opacidades parcheadas y nódulos centrolobulillares en vidrio esmerilado difusos de aspecto inflamatorio-infeccioso, sugerentes de sobreinfección. Considerar micobacterias dentro del diagnóstico diferencial. Leve enfisema pulmonar. Adenopatías mediastínicas de aspecto reactivo. Ateromatosis aortocoronaria y de troncos supraaórticos con algunas placas de aspecto vulnerable, según lo descrito. Bocio tiroideo. Aparente engrosamiento parietal del fondo gástrico que se sugiere estudiar dirigidamente. Colecistolitiasis. Signos de nefropatía crónica.